Informe de TC de tórax
Hallazgos: Árbol tráqueo-bronquial principal permeable. Pulmones sin imágenes de condensación. Pequeños nódulos pulmonares, no mayores de 3 mm (al menos 4), posiblemente de benigno. Opacidades lineales irregulares en ambos ápices pulmonares de aspecto residual. Grandes vasos mediastínicos de trayecto y calibre normal. No se observa derrame pleural ni derrame pericárdico. No se observa linfonodos mediastínicos aumentados de tamaño. Corazón con prominencia las cavidades cardíacas derechas y la aurícula izquierda. Esqueleto óseo sin evidencia de lesión destructiva ni infiltrativa.
Impresión: Pequeños nódulos pulmonares de naturaleza indeterminada. Leves cambios cicatriciales apicales.